Tomografía computada de tórax
Descripción de hallazgos: Moderada cantidad de secreciones y contenido de partes blandas traqueales, en bronquios fuentes y bronquios segmentarios del lóbulo medio y de ambos lóbulos inferiores. Tubo traqueal a 4 cm de la carina. Opacidades de relleno alveolar, en vidrio esmerilado y condensación comprometiendo parcialmente todos los segmentos pulmonares con predominio de los segmentos basales y posteriores. Superficies pleurales y pericardio sin alteraciones. Corazón de tamaño normal. Grandes vasos mediastínicos de trayecto y calibre normales. La arteria pulmonar mide 28 mm. No se observan linfonodos mediastínicos aumentados de tamaño. Esqueleto torácico sin lesiones. Sonda enteral con extremo distal en esófago toráxico a nivel de T4. Aumento de volumen tiroideo, con imágenes nodulares bilaterales de densidad heterogénea de hasta 16 mm.
Impresión: Focos de condensación bilaterales con mayor compromiso de segmentos posteriores asociado a moderada cantidad de contenido en la vía aérea compatible con neumonia aspirativa. Bocio multinodular